TC de tórax
Hallazgos: Árbol tráqueo-bronquial principal permeable. Enfermedad pulmonar difusa caracterizada por opacidades reticulares y vidrio esmerilado, con escasas bronquiolectasias por tracción como elementos de fibrosis. De distribución preferentemente periférica y basal. Nódulo sólido de 4 mm de base pleural, en segmento medial del lóbulo medio. (imagen 112) No se observa derrame pleural. Linfonodo para traqueal izquierdo discretamente aumentado de tamaño (mide 12 mm), hallazgo habitual en enfermedad pulmonar difusa. Grandes vasos mediastínicos de trayecto y calibre normal. Corazón de tamaño normal.
Impresión: Enfermedad pulmonar difusa con escasos elementos de fibrosis, sin características típicas de UIP. Pequeño nódulo pulmonar derecho, de naturaleza indeterminada.